Informe de TC de tórax

Hallazgos:
Se logra adecuado contraste a nivel de arteria pulmonar y ramas segmentarias. No se observan defectos de llene sugerentes de trombos. Arteria pulmonar a nivel de la bifurcación aumentada de calibre, con diámetro de 32 mm. Corazón de tamaño aumentado, sin desviación de septo y con relación VD/VI menor a 1. Aorta elongada con calcificaciones. Arterias coronarias con calcificaciones. Los vasos arteriales supraaórticos presentan trayectos tortuosos, con calcificaciones en sus paredes. Árbol tráqueo-bronquial principal permeable, con calcificaciones en las paredes. Pulmones hipoinsuflados. Densidades bilaterales con patrón en mosaico, posiblemente por hipoinsuflación. No se observa condensaciones ni nódulos pulmonares mayores de 4 mm. Atelectasias subsegmentarias en ambas bases pulmonares. No se observa derrame pleural. No se observa linfonodos mediastínicos aumentados de tamaño.

Impresión:
Examen sin evidencia actual de tromboembolismo pulmonar. Cardiomegalia. Aumento de calibre de la arteria pulmonar sospechoso de hipertensión pulmonar. Ateromatosis aórtica, de arterias coronarias y troncos arteriales supraaórticos.